Hallazgos: Árbol tráqueo-bronquial principal permeable. Ascenso diafragmatico derecho Nódulos pulmonares bilaterales compatibles con implantes secundarios. Persiste condensación y disminución de volumen en el lóbulo inferior derecho. Han aparecido focos de relleno alveolar en el lóbulo superior izquierdo. Bandas atelectasicas y leve condensación subpleural izquierda. No se observa derrame pleural. Grandes vasos mediastínicos de trayecto y calibre normal. Aterosclerosis aortica. No se observa linfonodos mediastínicos aumentados de tamaño. Corazón de tamaño normal.
Impresión: Nódulos pulmonares bilaterales compatibles con implantes secundarios. Los focos de relleno alveolar bilateral pueden estar en el contexto de un compromiso infeccioso pulmonar.